DESCRIPCIÓN DE HALLAZGOS: Vía aérea principal permeable. No se observa focos de condensación ni nódulos pulmonares mayores de 4 mm. No se identifica derrame pleural. Pericardio sin alteraciones. Grandes vasos del mediastino permeables y de calibre conservado. Corazón de tamaño normal. No se observa adenopatías mediastínicas, hiliares ni axilares. Esqueleto torácico sin lesiones de aspecto destructivo ni infiltrativo.
IMPRESIÓN: Control de seminoma, sin evidencia de diseminación torácica.